Tomografía computada de tórax
Hallazgos: Árbol tráqueo-bronquial principal permeable. Artefacto de movimiento e hipoinsuflación parcial. Atelectasia pasiva parcial de ambos lóbulos inferiores, con ascenso diafragmático. No se observa neumotórax. Ha aparecido laminar derrame pleural derecho y leve a izquierda. Persiste escaso enfisema centrolobulillar e imagen quística de contenido aéreo en el segmento lateral basal izquierdo, de 17 mm de diámetro, sin cambios respecto a estudio previo. Corazón de tamaño normal. Moderado neumomediastino. Grandes vasos de calibre normal. Leve ateromatosis cálcica aórtica. No se observan adenopatías mediastínicas. No se observan lesiones óseas traumáticas ni destructivas. Dos sondas enterales avanzadas hacia abdomen.
Impresión: Moderado neumomediastino. Atelectasias pasivas bibasales. Leve derrame pleural bilateral. Resto sin cambios respecto a estudio previo.